Informe de TC de tórax

Descripción de hallazgos:
El derrame pleural derecho ha aumentado, siendo actualmente de cuantía moderada a severa y determinando atelectasia completa del lóbulo inferior derecho, ha aumentado discretamente el componente nodular de partes blandas que compromete la totalidad de las superficies pleurales a ese lado. Ya no es visible neumotórax. Elementos lineales hiperdensos por pleurodesis derecha. A izquierda ha aparecido moderado derrame pleural asociado a discreto engrosamiento con realce de las hojas pleurales de aspecto nodular. En el mediastino han aumentado discretamente de tamaño, adenopatías paratraqueales inferiores y en la ventana aorto pulmonar. Tráquea y bronquios principales permeables. Bronquio traqueal superior derecho. Vena cava superior e inferior permeables. Arteria pulmonar y aorta torácica de calibre normal, permeable, corazón de tamaño normal, no observo derrame pericárdico. En cuanto al parénquima pulmonar han aumentado de tamaño los numerosos nódulos no calcificados bilaterales. También se observa engrosamiento de septos interlobulillares bilateral mayor a derecha.

Impresión diagnóstica:
Control de enfermedad neoplásica diseminada, aumento del derrame pleural derecho, aparición de derrame a izquierda. Aumento de tamaño de lesiones secundaria pulmonares.